TC de tórax
Hallazgos: Tráquea y bronquios permeables. Leve dilatación bronquial cilíndrica basal izquierda. No se observan focos de condensación. Persisten los nódulos pulmonares descritos previamente, el mayor de ellos de 8 mm en el lóbulo inferior derecho (imagen 220). Superficies pleurales normales, sin derrame. Aorta torácica y arteria pulmonar de calibre conservado. Vía venosa en vena cava superior. Corazón de tamaño normal. Linfonodos hiliares y mediastínicos de tamaño normal. No se identifican lesiones óseas.
Impresión: Pequeños nódulos pulmonares sin cambios.